Tomografía computada de tórax
Hallazgos: Tráquea y bronquios permeables, de calibre normal. No se observan focos de condensación. Nódulos pulmonares bilaterales que miden entre 4 y 16 mm de diámetro. Superficies pleurales normales. Linfonodos mediastínicos de tamaño normal. Grandes vasos de configuración y calibre conservado. Corazón de tamaño normal. Adenopatías axilares bilaterales, la mayor de ellas axilar izquierda de 4 x 01, x 2,2 cm. Nódulo tiroideo de 2 cm de diámetro. Alteración del trabeculado en el cuerpo vertebral de T4 el cual se sugiere estudiar en forma dirigida si clínicamente se justifica.
Impresión: Nódulos pulmonares bilaterales y adenopatías axilares. Alteración del trabeculado del cuerpo vertebral en T4 que se sugiere estudiar en forma dirigida si clínicamente se justifica.